TC DE TÓRAX
HALLAZGOS: Vía aérea principal permeable. Secreciones en el lumen de la tráquea. Pulmones sin imágenes de condensación ni nódulos mayores de 5 mm. Engrosamiento septal interlobulillar liso de predominio en las bases asociado a algunos focos de vidrio esmerilado. Moderado derrame pleural bilateral, más acentuado a derecha. Aumento del tamaño cardiaco a expensas de cavidades izquierdas. Calcificación severa del plano valvular aórtico. Ateromatosis aórtica, coronaria, de vasos supraaórticos y del origen de la arteria mesentérica superior. Dilatación de la aorta ascendente y del tronco de la arteria pulmonar, miden 46 y 33 mm respectivamente. Algunos linfonodos mediastínicos de hasta 11 mm. Esqueleto torácico sin lesiones traumáticas ni infiltrativas. Hígado de densidad conservada, de bordes romos e hipertrofia del lóbulo izquierdo y caudado. Nódulo suprarrenal izquierdo hipodenso (2 UH), compatible con adenoma, de 14 mm.
IMPRESIÓN: Signos de edema pulmonar. Moderado derrame pleural bilateral. Cardiomegalia. Signos de valvulopatía aórtica. Dilatación de la aorta ascendente y del tronco de la arteria pulmonar. Ateromatosis aortocoronaria. Signos de daño hepático crónico. Adenoma suprarrenal izquierdo.